INFORME DE TC DE TÓRAX

ANTECEDENTES:
Exposición a sílice. No se cuenta con tomografías previas.

DESCRIPCIÓN DE HALLAZGOS:
Vía aérea principal permeable. Engrosamiento difuso las paredes bronquiales. No se observa focos de condensación ni nódulos pulmonares de morfología sospechosa. Patrón micronodular pulmonar bilateral de predominio superior con compromiso de las superficies pleurales y de los septos interlobulillares. No se observa derrame pleural. Grandes vasos mediastínicos de calibre normal. Corazón de tamaño normal, con calcificaciones coronarias. No se observa derrame pericárdico. Adenopatías mediastínicas paratraqueales superiores derechas e inferiores bilaterales, paraaórticas, subcarinales, paraesofágicas e hiliares izquierdas de hasta 12 mm, la mayoría con tenue calcificación. Sin lesiones óseas de carácter agresivo. Hígado aumentado de tamaño, con disminución difusa de la densidad. Adenopatía de 12 mm relación a la curvatura menor gástrica.

IMPRESIÓN DIAGNÓSTICA:
Patrón micronodular perilinfático pulmonar bilateral asociado a adenopatías mediastínicas calcificadas, compatible con neumoconiosis (silicosis). Ateromatosis aortocoronaria. Esteatosis hepática difusa. Adenopatía abdominal, inespecífica.